Descripción de hallazgos:
Se obtiene contraste adecuado de la arteria pulmonar y sus ramas. Se observa defectos de llene centrales en ambas arterias interlobares con extensión hacia las ramas de los segmentos superiores de los lobulos inferiores, segmento lingular y segmentos basales del lobulo inferior derecho. Corazón de tamaño normal. Relación VD/VI mayor a 1. Árbol tráqueo-bronquial principal permeable. Grandes vasos mediastínicos de trayecto y calibre normal. Pulmones bien insuflados, sin sombras de condensación ni nódulos. Finas imágenes lineales de aspecto residual en el lobulo inferior izquierdo. No se observa linfonodos mediastínicos aumentados de tamaño.

Impresión:
Tromboembolismo pulmonar bilateral. Relación VD/VI mayor a 1, lo que puede indicar sobrecarga VD.